INFORME DE TC DE TÓRAX
HALLAZGOS: ECMO veno-arterial, con extremos distales de cánulas en arteria subclavia derecha y en porción torácica de vena cava inferior. Se han instalado cuatro tubos de drenaje subxifoideos, dos con extremos distales a cada cavidad pleural y otros dos en mediastino anterior. Tubo traqueal a 36 mm de la carina. Algunas secreciones en bronquio fuente derecho e intermediario. Pequeña colección con densidad hemática en mediastino anterior en relación al aspecto anterior de la aorta ascendente de aproximadamente 31 x 29 mm. Se han agregado escasas burbujas de gas en mediastino. Ha disminuido el derrame pericárdico de densidad hemática, actualmente de 11mm de espesor y con densidad de 43 UH. En este estudio no gatillado, no identifico colecciones pseudoaneurismáticas adyacentes a la raíz aórtica. Cámaras cardíacas sin cambios. No aprecio trombosis intracavitarios ni en ramas evaluables de la arteria pulmonar. Imágenes de condensación del aspecto posterior en lóbulos superiores, língula y lóbulo medio. También se observan imágenes de consolidación y algunas áreas en vidrio esmerilado en el espesor de ambos lóbulos inferiores. Leve hidroneumotórax derecho y leve derrame izquierdo, con posible componente hemático a derecha. Catéteres yugulares derecho e izquierdo con sus extremos distales en venas cava superior e innominada respectivamente. Alambres de esternotomía continuos, con adecuado afrontamiento de los fragmentos esternales. Discretos cambios edematosos y enfisema adyacente. Leve enfisema de la pared en región pectoral derecha. Resto del estudio sin nuevos hallazgos.
IMPRESIÓN: Hallazgos sugerentes de extensa neumonía multifocal. La imagen de consolidación de lóbulos inferiores también impresiona de origen inflamatorio infeccioso. Leve hidroneumotórax derecho y leve derrame pleural izquierdo, con posible componente hemático a derecha. Se han agregado una pequeña colección hemática en mediastino anterior y mínimo neumomediastino. Correlacionar temporalidad del neumomediastino con instalación de tubos de drenaje subxifoideos. Disminución del derrame pericárdico.